Informe de TC de tórax

Descripción de hallazgos:
Se logra adecuado contraste a nivel de arteria pulmonar y ramas segmentarias. No se observan defectos de llene sugerentes de trombos. Arteria pulmonar a nivel de la bifurcación aumentada de calibre, mide 32mm. Ventrículo derecho levemente aumentado de tamaño respecto al izquierdo, sin desviación de septo y con relación VD/VI mayor a 1. Árbol tráqueo-bronquial principal permeable. Aorta de calibre normal, con placas ateromatosas calcificadas. Pulmones poco insuflados, atelectasia del lóbulo inferior izquierdo, con un área tumefacta e hipodensa del segmento basal lateral, que mide 3,5 cm y es compatible con una masa. Se observan innumerables nódulos pulmonares distribuidos en forma homogénea, al azar, de entre 1 y 5 mm. Leve derrame pleural izquierdo. Engrosamiento de partes blandas en torno al bronquio interlobar izquierdo de aspecto neoplásico. En cortes abdominales se ve signos de daño hepático crónico.

Impresión:
Examen negativo para tromboembolismo pulmonar. Masa del lóbulo inferior izquierdo asociada a compromiso pulmonar multinodular difuso , que plantea neoplasia broncogenica con diseminación hematógena e hiliar. Signos de hipertensión pulmonar, asociado a sobrecarga ventricular derecha. Ateromatosis calcica aórtica. Daño hepático crónico.